Informe de TC de tórax

Descripción de hallazgos:
Vía aérea central permeable. Pequeño traqueocele en el aspecto posterolateral derecho del tercio superior de la tráquea de 3 mm. No identifico focos de condensación. Nódulo subpleural de 6 mm. apical derecho. Pequeños focos de engrosamiento pleuroparenquimatoso apical bilateral asociado a leve dilatación bronquial. Derrame pleural bilateral de moderada a severa cuantía, sin signos de loculación con atelectasias pasivas completa del lóbulo inferior izquierdo y prácticamente completa de del lóbulo inferior derecho. No identifico neumotórax. Corazón de tamaño normal, sin derrame pericárdico. Signos tomográficos de anemia. Grandes vasos mediastínicos de trayecto calibre normal con ateromatosis calcificada de la aorta, vasos supraaórticos y arteria coronaria. No identifico adenopatías mediastínicas. Fractura de insuficiencia de los cuerpos vertebrales T10 y T11, de aspecto no reciente. Secuelas de fractura del tercer al séptimo arcos costales anteriores derechos y del tercer al sexto arcos costales anteriores izquierdos En segmentos visibles de abdomen se identifican cambios postquirúrgicos de esofago yeyuno anastomosis y muñon duodenal.

Impresión:
Derrame pleural bilateral de moderada a severa cuantía sin signos de loculación. Pequeño nódulo subpleural apical derecho, indeterminado. Ateromatosis aórtica, de vasos supraaórticos y arteria coronaria. Fracturas de los cuerpos vertebrales T10 y T11 y de arcos costales anteriores bilaterales de aspecto no reciente.